Informe de TC de tórax
Hallazgos: Se identifica tubo endotraqueal a 23 mm de la carina. Vía aérea central permeable. Leve engrosamiento bronquial difuso. Pulmones con imágenes parcheadas de condensación en ambos lóbulos inferiores peribroncovascular y subpleural. Leve retículo subpleural asociado a tenue vidrio esmerilado en ambos lóbulos superiores y en menor cuantía en el lóbulo medio y lóbulos inferiores. No se identifican nódulos pulmonares mayores de 5 mm de diámetro de aspecto sospechoso. Mínimo derrame pleural bilateral. No se identifica derrame pericárdico. Corazón aumentado de tamaño. Ateromatosis calcificada aórtica y de arterias coronarias. Grandes vasos mediastínicos de trayecto y calibre normal. Tronco de la arteria pulmonar mide 25 mm de diámetro. No se observan linfonodos mediastínicos aumentados de tamaño. Fracturas de los arco anteriores entre la tercera y quinta costillas derechas y segunda y quinta costillas izquierdas. Fractura no desplazadas del tercio medio del cuerpo esternal En la porción visible del abdomen destaca colecistolitiasis y dilatación de la vía biliar extrahepática mide hasta 8 mm de diámetro, sin factor obstructivo evidente.
Impresión: Pequeñas condensaciones pulmonares parcheadas, bilaterales en las bases pulmonares, considerar neumonía por aspiración dentro de las posibles causas. Retículo sub-pleural asociado a leve opacidad de vidrio esmerilado subpleurales y bilaterales sugerente de enfermedad pulmonar intersticial difusa. Mínimo derrame pleural bilateral. Fracturas costales bilaterales. Fractura esternal. Cardiomegalia. Ateromatosis aórtica y de arterias coronarias calcificada. Colecistolitiasis. Dilatación de la vía biliar extrahepática, sin factor obstructivo evidente.